Tomografía computada de tórax
Descripción de hallazgos: Árbol traqueo-bronquial principal permeable. Pulmones hipoinsuflados. Múltiples opacidades nodulares mal definidas bilaterales de distribución aleatoria en ambos campos pulmonares, de predominio central, que varían entre 4 y 15 mm. Septos interlobulillares con engrosamiento liso y del intersticio peribroncovascular en lóbulos inferiores. Atelectasias basales posteriores en lóbulos inferiores asociados a derrame pleural bilateral leve a derecha y laminar a izquierda. Enfisema paraseptal mínimo izquierdo. Corazón de tamaño normal, con moderado derrame pericárdico. Configuración normal de grandes vasos mediastínicos, sin embargo, se observa un defecto de llene excéntrico hipodenso en la vena yugular derecha. Algunas calcificaciones parietales aórticas. No se observa linfonodos mediastínicos aumentados de tamaño. Catéter venoso yugular derecho con extremo distal insinuado en aurícula derecha. Esqueleto torácico sin lesiones óseas traumáticas ni destructivas.
Impresión: Opacidades nodulares pulmonares bilaterales sugerentes de aspegilosis angioinvasiva. Derrame pleural leve mayor a derecha y derrame pericárdico moderado. Signos de edema pulmonar. Trombosis parcial de vena yugular derecha.